TC de tórax
Hallazgos: Examen técnicamente adecuado, con buena opacificación de la arteria pulmonar y sus ramas. No se observan defectos de llene en el árbol arterial pulmonar compatibles con trombos. Tronco de la arteria pulmonar de 23 mm de diámetro. Cámaras cardiacas de tamaño conservado, con relación VD/VI < 1. Grandes vasos mediastínicos sin alteraciones. No se observan linfonodos mediastínicos aumentados de tamaño. Moderado derrame pleural bilateral Pericardio sin alteraciones. Árbol traqueo-bronquial principal permeable, con escaso contenido luminal de secreciones en relación al aspecto posterior de la tráquea. Atelectasia completa del lóbulo inferior derecho y de los segmentos posterior y lateral del lóbulo inferior izquierdo. Resto del parénquima pulmonar sin imágenes de condensación ni nódulos. Esqueleto torácico sin lesiones traumáticas ni destructivas evidentes.
Impresión: Examen sin evidencias de tromboembolismo pulmonar. Moderado derrame pleural bilateral asociado a atelectasia completa del lóbulo inferior derecho y parcial del lóbulo inferior izquierdo.